Informe de TC de tórax

Descripción de hallazgos:
Árbol traqueo-bronquial principal permeable. Foco de condensación derecho de menor tamaño al correlacionar con el estudio anterior. Persisten bronquiectasias cilíndricas en lóbulo medio y ambos lóbulos superiores, con impactación mucosa de bronquios subsegmentarios. Bandas atelectásicas en la língula, sin cambios. Pequeña opacidad en vidrio esmerilado en segmento posterior del LSD. (IMG 62) Pequeños nódulos pulmonares de 3 mm en segmento apical del LSD y segmento anterior del LID. (IMG36 y 103), de aspecto indeterminado. Superficies pleurales y pericardio sin alteraciones. Corazón de tamaño normal. Grandes vasos mediastínicos de trayecto y calibre normales. Algunas placas parietales calcificadas en arco aórtico. No se observan linfonodos mediastínicos aumentados de tamaño. Esqueleto torácico sin lesiones destructivas.

Impresión:
Foco de condensación en segmento lateral del lóbulo medio de menor tamaño que en estudio anterior. Bronquiectasias derechas e impactación mucosa sin variaciones. Pequeños nódulos pulmonares, de aspecto indeterminado. Bandas atelectásicas en la língula. Ateromatosis cálcica de la aorta.